Informe de TC de tórax

Hallazgos:
Vía aérea principal permeable. No se observa imágenes de condensación. No se observa derrame pleural ni neumotórax. Grandes vasos mediastínicos de trayecto y calibre normales. Corazón de tamaño normal. No se observa derrame pericárdico. Linfonodos mediastínicos e hiliares de tamaño normal.

Impresión diagnóstica:
Examen sin evidencias de diseminación intratorácica de enfermedad de base.